Tomografía computada de tórax

Descripción de hallazgos:
Vía aérea principal permeable. Algunas bronquiectasias cilíndricas en lóbulos inferiores. Imágenes de impactación mucosa de la vía aérea distal. Extenso foco de condensación con broncograma aéreo que compromete los segmentos anterior y lingular superior del lóbulo superior izquierdo, el cual muestra escaso realce con el uso de contraste. Existen además otros pequeños focos de condensación bilaterales asociados a áreas de vidrio esmerilado y algunos nódulos centrolobulillares en los segmentos lingular inferior, segmento posterior del lóbulo superior derecho y en todos los segmentos del lóbulo inferior izquierdo. Lóbulo medio con atelectasia parcial y disminuido de volumen. Atelectasias subsegmentarias bibasales. Moderado a severo enfisema centrolobulillar confluente, con algunos quistes subpleurales de hasta la 20 mm en el lóbulo superior izquierdo. Adenopatías subaórticas, paratraqueales inferiores bilaterales e hiliares bilaterales de hasta 16 mm. Grandes vasos mediastínicos de trayecto normal. Tronco de la arteria pulmonar de 25 mm. Ateromatosis cálcica de la aorta y troncos supra aórticos. Corazón de tamaño normal. Calcificaciones en arterias coronarias. Pequeño nódulos tiroideos de hasta 5 mm. Fracturas por acuñamiento anterior y aplastamiento de cuerpos vertebrales dorsales y lumbares. No se observan lesiones óseas infiltrativas en el estudio torácico.

Impresión:
Neumonía multifocal, con extensa condensación en lóbulo superior izquierdo - língula, que se sugiere controlar. Adenopatías hiliares y mediastínicas. Bronquiectasias en lóbulos inferiores. Enfisema centrolobulillar. Ateromatosis aortocoronaria y de troncos supraaórticos. Múltiples fracturas antiguas en cuerpos vertebrales dorsales y lumbares.